Tomografía computada de tórax
Hallazgos: Árbol traqueo-bronquial principal permeable. Nódulo solido en segmento basal lateral del lóbulo inferior izquierdo de 3 mm (imagen 191), no visible en cortes de tórax de tomografía de abdomen de 2017. No identifico focos de condensación. Superficies pleurales y pericardio sin alteraciones. Corazón de tamaño normal. Grandes vasos mediastínicos de trayecto y calibre normal. El tronco de la arteria pulmonar mide 25 mm. No observo linfonodos mediastínicos mayores a 10 mm. Esqueleto torácico sin lesiones de aspecto destructivo. Espondilosis dorsal. Nódulo sólido mamario izquierdo de 22 mm y nódulo mamario derecho de 20 mm. Presencia de tejido tímico en mediastino anterior, posiblemente por hiperplasia.
Impresión diagnóstica: Pequeño nódulo pulmonar del lóbulo inferior izquierdo, de naturaleza indeterminada. Nódulos mamarios bilaterales, se sugiere estudio dirigido.